Tomografía computada de tórax

Descripción de hallazgos:
Árbol traqueobronquial permeable, con bronquiectasias cilíndricas bilaterales de predominio izquierdo. Algunas impactaciones mucosas en la vía aérea distal. Diafragma izquierdo ascendido. Bandas atelectásicas en lóbulo superior izquierdo, donde se asocian a engrosamiento pleural, retracción bronquial y disminución de volumen. Foco de relleno alveolar y vidrio esmerilado en segmento basal posterior del lóbulo inferior derecho. Nódulo de 4 mm en el segmento apical del lóbulo superior derecho (imagen 43). Otros pequeños nódulos de hasta 3 mm bilaterales. Superficies pleurales y pericardio sin alteraciones. Grandes vasos mediastínicos de calibre y trayecto normales. Ateromatosis cálcica leve en arco aórtico y aorta descendente. No se observan linfonodos aumentados de tamaño. Corazón de tamaño normal. Espondilosis de columna dorsal con hipercifosis. Fenómenos de retrolistesis de columna lumbar. No se observa lesiones traumáticas ni infiltrativas de esqueleto torácico.

Impresión:
Atelectasia cicatricial del lóbulo superior izquierdo. Bronquiectasias bilaterales. Opacidad pulmonar basal posterior derecha, posiblemente por proceso inflamatorio-infeccioso. Pequeño nódulo del lóbulo superior derecho de naturaleza indeterminada. Ateromatosis aórtica.